Tomografía computada de tórax

Hallazgos:
Se logra adecuada concentración del medio de contraste a nivel del tronco de la arteria pulmonar. No se identifican defectos de llenado sugerentes de trombos. Árbol tráqueo-bronquial principal permeable. Pulmones bien insuflados, sin imágenes de condensación ni nódulos. No se observa derrame pleural. No se observa linfonodos mediastínicos aumentados de tamaño. Grandes vasos mediastínicos de trayecto y calibre normal, permeables. Catéter venoso central yugular derecho, con extremo distal en aurícula derecha. Corazón de tamaño normal.

Impresión:
Examen sin hallazgos significativos.